TC DE TÓRAX
DESCRIPCIÓN DE HALLAZGOS: Árbol traqueo-bronquial principal permeable. No se observa imágenes de condensación ni nódulos sospechosos. Superficies pleurales y pericardio sin alteraciones. Corazón de tamaño normal. Grandes vasos mediastínicos de trayecto y calibre normales. Pequeña placa calcificada en arteria subclavia derecha. No se observan linfonodos mediastínicos ni axilares aumentados de tamaño. Esqueleto torácico sin lesiones traumáticas ni infiltrativas evidentes. Catéter de quimioterapia en hemitórax superior izquierdo, con extremo distal del catéter insinuado en aurícula derecha.
IMPRESIÓN: Examen sin evidencia de diseminación torácica de primario conocido en seguimiento.